Tomografía computada de tórax
Hallazgos: Árbol tráqueo-bronquial principal permeable. Grandes vasos mediastínicos de trayecto y calibre normal. Pulmones bien insuflados, sin imágenes de condensación ni nódulos. Fina banda atelectásica basal derecha No se observa derrame pleural. No se observa linfonodos mediastínicos aumentados de tamaño. Cavidades cardiacas de tamaño aumentado. Atermoatosis coronaria No se observa derrame pericárdico Sonda de alimentación naso enteral breproyectada
Impresión: Aumento de tamaño de cavidades cardiacas Ateromatosis coronaria